Informe de TC de tórax

Hallazgos:
Tráquea y bronquios principales permeables. Pequeños focos de condensación periféricos asociados a opacidades en vidrio esmerilado en los segmentos posterior del lóbulo superior derecho y basal posterior del lóbulo inferior izquierdo. Además se identifican otros focos de opacidad en vidrio esmerilado en segmentos anterior y apical de lóbulo superior derecho, en el lóbulo medio, en el segmento superior de lóbulo inferior derecho y en el segmento basal lateral del lóbulo inferior izquierdo. Nódulo de 7 mm en segmento lateral del lóbulo inferior derecho, de morfología poligonal y paracisural, que puede corresponder a un linfonodo intrapulmonar. Opacidades de aspecto atelectásico en segmentos posteriores de lóbulo inferior derecho. Pericardio sin alteraciones. Derrame pleural laminar derecho. Grandes vasos mediastínicos de calibre y trayecto conservados. Placas ateromatosas hipodensas, parcialmente calcificadas en aorta. Corazón de tamaño normal. Calcificaciones en vasos coronarios. No se observan linfonodos mediastínicos mayores de 10 mm. Adenopatía hiliar derecha de 13 mm. Esqueleto torácico sin lesiones infiltrativas evidentes. Fractura del 11° arco costal posterior derecho, sin signos de consolidación. Fractura antigua del 9º arco costal posterior izquierdo.

Impresión:
Pequeños focos de condensación y opacidades en vidrio esmerilado multifocales, de posible origen infeccioso - inflamatorio. Adenopatía hiliar derecha. Derrame pleural laminar derecho. Ateromatosis aortocoronaria. Fractura de arcos costales posteriores según lo descrito.